Hallazgos:
Árbol tráqueo-bronquial principal permeable. Grandes vasos mediastínicos de trayecto y calibre normal. Timo de tamaño normal para la edad. Aorta ascendente de 24 mm de diámetro. Aorta descendente de 21 mm de diámetro. Aorta calibre normal, sin ateromatosis. Tronco arteria pulmonar de 19 mm de diámetro. Pulmones bien insuflados, sin imágenes de condensación. No se observa derrame pleural. No se observa linfonodos mediastínicos aumentados de tamaño. Corazón de tamaño normal.

Impresión diagnóstica:
Sin hallazgos de significado patológico.